Tomografía computada de tórax
Descripción de hallazgos: Examen con artefacto de movimiento. Árbol tráqueo-bronquial principal permeable. Grandes vasos mediastínicos de trayecto y calibre normal. Pulmones moderadamente insuflados, se visualizan un granuloma calcificado de 3 mm en el lóbulo inferior derecho. Banda atelectásica basal izquierda. No se observa derrame pleural. No se observa linfonodos mediastínicos aumentados de tamaño. Linfonodo axilar izquierdo que mide 8 mm. Corazón de tamaño normal. Con válvulas de recambio aórtica y mitral. Suturas esternales indemnes.
Impresión: Granuloma calcificado en el pulmón derecho. Valvulopatia mitral y aórtica operada.